TC de tórax
Hallazgos: Tráquea y bronquios principales permeables. Pulmones adecuadamente insuflados, sin imágenes de condensación. Pequeños nódulos calcificados menores a 2 mm, en el lóbulo inferior derecho y lóbulo superior izquierdo, benignos. Se observa un pequeño nódulo de 2 mm en el LSI no calcificado. Nódulo de 5 mm yuxtapleural en la región posterior del lóbulo inferior derecho, de aspecto benigno. Grandes vasos mediastínicos de calibre y trayecto conservado. El tronco de la arteria pulmonar mide 23 mm, la aorta ascendente 28 mm y la aorta descendente 21 mm de diámetro respectivamente. No se observan linfonodos mediastínicos ni hiliares aumentados de tamaño. Pericardio sin alteraciones. Superficie pleural sin alteraciones. No se observa derrame pleural. Esqueleto óseo torácico sin alteraciones significativas. En la región mamaria derecha se identifica lesión nodular lobulada de 14 mm de diámetro mayor con densidad de partes blandas, de naturaleza indeterminada.
Impresión: Pequeño nódulo en el lóbulo superior izquierdo no calcificado, de naturaleza indeterminada. Nódulo mamario derecho, según lo descrito que se sugiere evaluar en forma dirigida.